TOMOGRAFÍA COMPUTADA DE TÓRAX

DESCRIPCIÓN DE HALLAZGOS:
Tráquea y bronquio principal derecho permeables. Bronquio principal izquierdo amputado, en relación a gran masa heterogénea, lobulada, de bordes irregulares que realzan con la administración de contraste, de centro hipodenso, que ocupa todo el campo pulmonar izquierdo y que se extiende al mediastino, presenta invasión del techo de la aurícula izquierda , invasión del tronco de arteria pulmonar, con un componente intravascular que ocupa la aproximadamente la mitad del lumen. Oclusión completa de la rama izquierda y arteria pulmonar y ocupación parcial por trombo tumorales de la rama derecha , algunos defectos de llene distales, en ramas inferiores, probablemente también de origen tumoral. Oclusión de la vena pulmonar superior izquierda. Engrosamiento nodular del pericardio y moderado derrame pleural izquierdo, posiblemente neoplásicos. Nódulo pulmonar derecho de 18 mm en segmento apical (Imagen 73) Corazón de tamaño normal. Esqueleto torácico sin evidencia de lesiones traumáticas ni destructivas, con algunos cambios degenerativos.

IMPRESIÓN:
Masa con epicentro en el hemitórax izquierdo, invasión del mediastino con componente intravascular, que determina suboclusión del tronco de la arteria pulmonar y rama pulmonar derecha, y oclusión de la rama izquierda con trombos distales de probable origen tumoral. Oclusión tumoral broncovascular del pulmón izquierdo. Nódulo pulmonar metastásico derecho. Signos de invasión de pleural y pericardio.